HALLAZGOS:
Árbol tráqueo-bronquial principal permeable. Bronquiectasias cilíndricas bilaterales con predominio en los lóbulos inferiores. Engrosamiento bronquial bilateral basal asociado a tapones mucosos e imágenes de árbol en brote en la base pulmonar derecha Atelectasias subsegmentarias basal anterior derecha y lingular Masa sólida mal definida en el segmento basal posterior del lóbulo inferior derecho. Nódulos pulmonares sólidos de morfología espiculada en relación a la cisura mayor izquierda de aproximadamente 25 x 8 mm, en el segmento anterior del lóbulo superior derecho de aproximadamente 12 mm. Nódulo cavitado en el ápice izquierdo de 8 mm. Nódulos sólidos en relación a la pleura en el segmento medial basal izquierdo de 17 y 14 mm. Grandes vasos mediastínicos de trayecto y calibre normal. Tronco de la arteria pulmonar mide 20 mm. Ateromatosis cálcica de la aorta, troncos supraaórticos y de arterias coronarias Corazón de tamaño normal. No se observa derrame pericárdico No se observa derrame pleural. Adenopatías mediastínicas pared pretraqueales, subaórticas y paraaórticas de hasta 14 mm. Esqueleto torácico sin lesiones infiltrativas

IMPRESIÓN:
Masa pulmonar sólida de aspecto neoplásico en segmento posterior basal del lóbulo inferior derecho. Nódulos pulmonares sólidos bilaterales y adenopatías mediastínicas, según lo descrito Bronquiolitis infecciosa. Se sugiere descartar dentro de las causas un Mycobacterio atípico Atelectasia subsegmentaria basal anterior derecha y de la língula. Ateromatosis cálcica de la aorta, troncos supraaórticos y arterias coronarias.